Informe de TC de tórax

Descripción de hallazgos:
Se logra adecuado contraste a nivel de arteria pulmonar y ramas segmentarias. No se observan defectos de llene sugerentes de trombos. Arteria pulmonar a nivel de la bifurcación, mide 31 mm. Silueta cardiaca en limite alto, a expensas del ventrículo izquierdo, sin desviación de septo y con relación VD/VI menor a 1. Árbol tráqueo-bronquial principal permeable. Grandes vasos mediastínicos de trayecto y calibre normal. Pulmones bien insuflados, sin imágenes de condensación. Escaso enfisema centrolobulillar en los lóbulos superiores. Nodulo solido subpleural de 7mm, del segmento basal posterior del LII. No se observa derrame pleural. No se observa linfonodos mediastínicos aumentados de tamaño. Ateromatosis calcica de aorta.

Impresión:
Examen sin evidencias de tromboembolismo pulmonar. Cardiomegalia. Nódulo sólido de 7mm en el segmento basal posterior del LII adosado a la superficie pleural, posiblemente linfonodo intrapulmonar. Enfisema leve.